Informe de TC de tórax
Hallazgos: Corazón aumentado difusamente de tamaño, especialmente de las cavidades izquierdas. Ateromatosis aórtica y de arterias coronarias. Leve derrame pericárdico. El tronco de la arteria pulmonar se observa dilatado, mide 3.9 cm de diámetro. Engrosamiento de paredes bronquiales en las regiones centrales de ambos pulmones, mas destacado en los lóbulos inferiores. En el lóbulo inferior derecho se observan algunos bronquios distales de pared engrosada. En el parénquima pulmonar se visualizan tenues áreas de mayor y menor densidad que le dan un aspecto en mosaico, alteración que se encuentra difusamente distribuida pero es algo más destacado en el pulmón derecho. No se visualizan nódulos centrolobulillares, compromiso reticular u otros hallazgos. Linfonodos hiliares y mediastínicos de tamaño normal. Linfonodo calcificado paratraqueal e hiliar derecho.
Impresión: Cardiomegalia principalmente a expensas de las cavidades izquierdas. Ateromatosis aórticas y de arterias coronaria. Leve derrame pericárdico. Hallazgos tomográficos compatibles con hipertensión pulmonar. El patrón en mosaico y engrosamiento de difuso de las paredes bronquiales sugieren una enfermedad inflamatoria de la vía aérea (bronquiolitis).